TC de tórax

Hallazgos:
Vía aérea central permeable. Atelectasia parcial de los lóbulos inferiores y ascenso de la cúpula frénica derecha. Nódulos pulmonares bilaterales de distribución al azar, sólidos, de distintos tamaños, que varían entre 3 y 7 mm. No se observa focos de condensación. Derrame pleural bilateral moderado, mayor a izquierda, sin signos de complicación. Corazón de tamaño conservado. Contenido endoluminal en la vena cava inferior, que la infiltra desde el hígado y se extiende hasta el lumen de la aurícula derecha, no se observa derrame pericárdico. Restantes vasos mediastínicos permeables y de calibre normal. Calcificaciones parietales aórticas y en el origen de los troncos supraaórticos. Linfonodos subaórtico y paracardíacos derechos aumentados de tamaño hasta 10 mm. Imagen hiperdensa de 12 mm en el mediastino posterior e inferior, inespecífica. Sin lesiones óseas de carácter agresivo.

Impresión diagnóstica:
Nódulos pulmonares bilaterales de aspecto secundario. Derrame pleural bilateral moderado. Trombo tumoral en vena cava inferior con extensión a aurícula derecha. Adenopatías mediastínicas. Ateromatosis aórtica.